Descripción de hallazgos: Aorta torácica permeable. No se observa flap de disección ni hematoma intramural. Medidas aórticas: Segmento Medida (mm) Anillo valvular aórtico 34 x 32 Porción sinusal 37 x 38 x 42 Unión sino-tubular 35 x 33 Aorta ascendente proximal 38 x 36 Aorta ascendente distal 37 x 37 Arco aórtico transverso 31 x 32 Arco aórtico distal 31 x 32 Istmo 32 x 32 Aorta descendente 31 x 31 Aorta infradiafragmática 28 x 26 Aorta a la altura del tronco celíaco 28 x 24 Aorta a la altura de la arteria mesentérica superior 25 x 26 Aorta a la altura de las arterias renales 24 x 22 Aorta infrarrenal 19 x 21 Válvula aórtica con placas de calcio de sus velos. Vasos supraaórticos permeables, de configuración habitual. Arterias bronquiales que emergen desde arteria subclavia derecha y aorta descendente proximal, aumentadas de calibre, similar a estudio previo. Marcapaso en tejido celular subcutáneo del hemitórax izquierdo, con electrodos en orejuela y VD apical. El tronco de la arteria pulmonar es de calibre normal. Corazón de tamaño normal, aumento del grosor de la pared VI, similar a estudio previo. No se observa derrame pericárdico. Ateromatosis cálcica de arterias coronarias. No se observa linfonodos mediastínicos aumentados de tamaño. No se observa derrame pleural ni engrosamientos pleurales. Árbol traqueo-bronquial principal permeable. No se observan focos de condensación. Pequeño nódulo en el segmento basal anterior del LII (imagen 205), sin cambios. No se observa nódulos sospechosos. Calcificación bronquiolar en el segmento basal posterior del lóbulo inferior derecho. Lesión lítica de aspecto no agresivo en el octavo arco costal anterior derecho, no presenta variación en tamaño o características. Nódulos hipodensos tiroideos. Hernia hiatal por deslizamiento. Quistes renales bilaterales de aspecto simple, el de mayor tamaño de 73 mm a izquierda. Defecto en la pared lateral derecha del abdomen, conteniendo parte del segmento VI del hígado, sin variaciones significativas. Algunos divertículos de colon descendente, sin signos de complicación actual.
Impresión: Mínima dilatación de la raíz aórtica, sin cambios respecto a su diámetro. El resto del estudio no ha variado.